Hallazgos:
Árbol traqueo bronquial principal permeable. Pulmones adecuadamente insuflados, sin imágenes de condensación ni nódulos. Opacidades lineales de aspecto cicatricial en lóbulo medio y lóbulo inferior izquierdo. En el lóbulo medio se asocian a bronquiectasias por tracción y atelectasias subsegmentarias. Superficies pleurales y pericardio sin alteraciones. Corazón de tamaño normal. Ateromatosis coronaria. Grandes vasos mediastínicos de trayecto y calibre normales. Ateromatosis cálcica aórtica. No se observan linfonodos mediastínicos aumentados de tamaño. Esqueleto torácico sin lesiones traumáticas ni infiltrativas evidentes.

Impresión diagnóstica:
Tenues cambios de aspecto cicatricial en lóbulo medio y lóbulo inferior izquierdo. Ateromatosis aórtica y coronaria.